Informe de TC de tórax
Descripción de hallazgos: Tráquea y bronquios principales permeables. No se identifican imágenes de condensación pulmonar ni nódulos pulmonares sospechosos. Enfisema paraseptal en el segmento apical del lóbulo inferior izquierdo. Bandas atelectásicas en el lóbulo inferior izquierdo. No se identifican linfonodos mediastínicos ni hiliares aumentados de tamaño. Prominencia del tronco de la arteria pulmonar hasta 31 mm de diámetro. Resto de grandes vasos mediastínicos de calibre y trayecto conservado. La aorta ascendente mide 33 mm y la aorta descendente mide 25 mm de diámetro mayor respectivamente. Corazón de tamaño normal. No se observa derrame pericárdico. Imagen paracardíaca derecha hipodensa, homogénea, ubicada en relación a la grasa epicárdica, de 28 mm x 19 mm en sus diámetros anteroposterior y transverso respectivamente, con una densidad de 6 UH. No se observa derrame pleural ni neumotórax. Espondilosis de la columna dorsal.
Impresión: Examen sin hallazgos sugerentes de diseminación secundaria en el tórax. Quiste pericárdico derecho. Leve aumento de calibre del tronco de la arteria pulmonar.